Informe de TC de tórax

Hallazgos:
Árbol tráqueo-bronquial principal permeable. Pulmones adecuadamente insuflados, sin imágenes de condensación ni nódulos de carácter sospechoso. Superficies pleurales y pericardio sin alteraciones. Corazón de tamaño normal. Grandes vasos mediastínicos de trayecto y calibre normales. Tronco de la arteria pulmonar de 24 mm de diámetro. No se observa linfonodos mediastínicos aumentados de tamaño. Esqueleto torácico sin lesiones de carácter agresivo evidentes.

Impresión diagnóstica:
Sin evidencias de diseminación en el tórax.